Informe de TC de tórax
Descripción de hallazgos: No se observan defectos de llenado en el territorio vascular pulmonar. El tronco de la arteria pulmonar principal mide 32 mm. La relación ventrículo derecho-ventrículo izquierdo es menor de 1. Pericardio normal. La aorta ascendente mide 43 mm y la aorta descendente 26 mm. Linfonodos mediastínicos de tamaño normal. Parénquima pulmonar de estructura conservada. En la glándula suprarrenal derecha se observa un nódulo de 18 mm cuya naturaleza no es posible definir dado que no se cuenta con cortes sin contraste endovenoso. Posiblemente corresponde a un adenoma.
Impresión: Sin hallazgos de TEP Arteria pulmonar prominente. Leve dilatación de aorta ascendente. Nódulo suprarrenal derecho.